Informe de TC de tórax

Descripción de hallazgos:
Tráquea y bronquios permeables, de calibre normal. Engrosamiento bronquial bilateral. Enfisema pulmonar centro lobulillar moderado, de predominio en los lóbulos superiores. No se observan focos de condensación ni nódulos. Superficie normales. Grandes vasos de trayecto y calibre conservados. Placas de ateromas calcificadas en la pared aortica. Corazón de tamaño normal. Pericardio sin alteraciones. Linfonodos hiliares y mediastínicos de tamaño normal.

Impresión:
Signos inflamatorios bronquiales. Enfisema pulmonar. Arteriosclerosis aórtica.